HALLAZGOS: Adecuada representación de la arteria pulmonar y su principales ramas que no muestran defectos que sugieran tromboembolismo. Corazón de tamaño normal, sin dilatación de VD. Aorta torácica elongada, tortuosa y severamente calcificada. Adenopatías en la región sub aórtica, de hasta 10 mm y subcarinales no confluentes. Derrame pleural bilateral de escasa cuantía. Tráquea y principal y bronquios permeables, cambios inflamatorios difusos de la vía aérea con algunos tapones mucosos hacia lóbulos inferiores. no han variado el moderado enfisema pulmonar, y la opacidades pulmonares calcificadas. Persiste la masa retráctil del lóbulo superior izquierdo sin cambios. Foco de bronquiolitis, y nódulo de 9 mm en lóbulo inferior izquierdo sin cambios.
IMPRESIÓN DIAGNÓSTICA: Examen negativo para tromboembolismo pulmonar. Ateromatosis aortocoronaria. Alteración difusa de la vía aérea, masa del lóbulo superior izquierdo, leve enfisema pulmonar sin cambios significativos. Se ha hecho evidente leve derrame pleural bilateral.